TC DE TÓRAX
ANTECEDENTES: Cáncer de recto, etapificación. Se cuenta con informe de tomografía de mayo de 2018.
DESCRIPCIÓN DE HALLAZGOS: Vía aérea principal permeable. No se observa focos de condensación. Algunas bandas parenquimatosas bibasales retráctiles, de aspecto cicatricial. Nódulos y masas pulmonares sólidos bilaterales de distribución al azar, de distintos tamaños, de predominio basal, la mayor en el segmento basal anterior del lóbulo inferior derecho, de 35 mm (previo descrito de 31 mm), varios presentan centro hipodenso, de aspecto necrótico. Nódulo en vidrio esmerilado en el segmento apical del lóbulo superior derecho de 12 mm, de similar tamaño que en informe previo. Leve enfisema pulmonar centroacinar. No se observa derrame pleural. Grandes vasos mediastínicos permeables y de calibre conservado. Algunas placas de ateroma parcialmente calcificadas parietales aórticas. Corazón de tamaño conservado, no se observa derrame pericárdico. Pequeños nódulos tiroideos bilaterales. Linfonodos cervicales inferiores bilaterales e hiliares derechos aumentados de tamaño hasta 19 mm en la región cervical inferior derecha, no descritos en examen previo. Ascenso del fondo y parte del cuerpo gástrico al tórax a través del hiato diafragmático. No se observa lesiones óseas de tipo infiltrativo. Calcificación de las partes blandas perihumerales.
IMPRESIÓN: Nódulos y masas pulmonares bilaterales compatibles con implantes secundarios. Nódulo en vidrio esmerilado persistente del lóbulo superior derecho, de naturaleza indeterminada. Adenopatías cervicales inferiores bilaterales e hiliares derechas. Ateromatosis aórtica. Pequeños nódulos tiroideos bilaterales. Hernia hiatal por deslizamiento. Leve enfisema pulmonar.